Informe de TC de tórax

Hallazgos:
Vía aérea principal permeable. Ha disminuido significativamente de tamaño la condensación con centro líquido del segmento basal lateral del lóbulo inferior derecho, actualmente mide 20 mm de diámetro transverso versus 40 mm en examen previo. También ha disminuido de tamaño un pequeño foco de relleno alveolar peribroncovascular con áreas hipodensas del segmento medial del lóbulo medio, mide 17 mm (versus 22 mm). No se observa otros focos de condensación. Bandas atelectásicas en lóbulo medio y lóbulos inferiores. No se observa neumotórax. Líquido laminar pleural derecho. Grandes vasos mediastínicos permeables y de calibre normal. Corazón de tamaño normal, no se observa derrame pericárdico. Linfonodos mediastínicos y axilares menores de 10 mm. Pequeña adenopatía hiliar inferior derecha de 7 mm. Sin lesiones óseas de carácter agresivo.

Impresión diagnóstica:
Significativa disminución de tamaño de la condensación abscedada del lóbulo inferior derecho.